Antecedentes clínicos de Ca de colon metastásico. No se cuenta con exámenes previos. Hallazgos. Tráquea y bronquios permeables. Secreciones traqueales. Nódulo sólido alargado que impresiona en relación a estructura vascular del segmento anterior del lóbulo superior derecho que mide 22 x 8 mm. No se identifica áreas de condensación. Masa hiliar derecha de aproximadamente 45 x 37 mm, impresiona corresponder a un conglomerado de adenopatías, presenta centro hipodenso probablemente necrótico, determina estenosis del bronquio para el segmento anterior del lóbulo superior derecho y de la arteria pulmonar para el lóbulo superior derecho. Adenopatía hipodensa subcarinal de 13 mm en el eje menor. Leve enfisema pulmonar paraseptal. Nódulos pulmonares calcificados bilaterales, benignos. No hay evidencias de derrame pleural. Corazón de tamaño normal. Calcificación de arterias coronaria. Arteria pulmonar de calibre conservado. Aorta de calibre normal, con múltiples placas de ateroma parcialmente calcificadas en las paredes, al igual que en troncos vasculares supraaórticos. Hernia hiatal por deslizamiento. No se identifica lesiones óseas destructivas. Múltiples lesiones hepáticas en ambos lóbulos de carácter secundario de primario conocido, descrita en TC abdomen previo.

Impresión:
Masa hiliar derecha, posiblemente conglomerado adenopático, asociada a obstrucción broncovascular del lóbulo superior derecho y adenopatía subcarinal. Nódulo endovascular en lóbulo superior derecho que puede corresponder a implante secundario. Leve enfisema pulmonar. Ateromatosis aortocoronaria. Hernia hiatal por deslizamiento.